INFORME DE TC DE TÓRAX
HALLAZGOS: Enfisema pulmonar centro lobulillar y para septal. Engrosamiento bronquial difuso. Derrame pleural bilateral moderado. Condensación periférica en el lóbulo inferior izquierdo sólo en parte asociado al derrame. Condensación asociado al derrame en el pulmón derecho. Grandes vasos de configuración normal. La aorta ascendente mide 30 mm y la descendente 28 mm. La arteria pulmonar principal mide 27 mm. Corazón aumentado de tamaño. Pericardio normal. Linfonodos mediastínicos normales.
IMPRESIÓN DIAGNÓSTICA: Cardiomegalia. Hallazgos de insuficiencia cardiaca Derrame pleural bilateral. Enfisema pulmonar. Condensación en el lóbulo inferior izquierdo. Condensación asociada al derrame en el lóbulo inferior derecho.